Descripción de hallazgos: Examen técnicamente adecuado, con buena opacificación de la arteria pulmonar y sus ramas. Defectos de llene sugerentes de trombos a nivel de las ramas segmentarias de la arteria pulmonar para el lóbulo medio y língula. Tronco de la arteria pulmonar de 27 mm de diámetro. Cámaras cardiacas de tamaño conservado, con relación VD/VI < 1. Resto de grandes vasos mediastínicos sin alteraciones. No se observan linfonodos mediastínicos aumentados de tamaño. Derrame pleural bilateral, de moderada cuantia a derecha y leve cuantia a izquierda. No se identifican engrosamiento pleurales. Pericardio sin alteraciones. Árbol traqueo-bronquial principal permeable. Pulmones hipo insuflados. Atelectasia pasiva parcial de ambos lóbulos inferiores. Numerosas lesiones óseas de aspecto agresivo que afectan los cuerpos vertebrales T3, T5, T7 y T12, destacando el colapso con fractura por aplastamiento del cuerpo vertebral del T7. Existe también lesiones líticas de arcos costales, en especial el 11° arco costal posterior izquierdo en donde la lesión se asocia a un componente de partes blandas de aproximadamente 58 x 39 m. Glandula tiroides aumentada de tamaño.
Impresión: Signos de tromboembolismo pulmonar segmentario bilateral, sin evidencias de sobre carga ventricular derecha. Derrame pleural bilateral, de moderada cuantía a derecha y leve cuantía a izquierda, asociado a atelectasia parcial de ambos lobulos inferiores. Metastasis óseas a nivel del cuerpos vertebrales y arcos costales, según lo descrito. Bocio difuso.